TC de tórax
Hallazgos: Aorta torácica de trayecto conservados en todos sus segmentos, presencia de tenue ateromatosis cálcica en aorta descendente y vasos supraorticos. Aneurisma de aorta abdominal infrarrenal con un trombo mural Medidas de la aorta: Segmento Medida (mm) Anillo valvular aórtico 28 Porción sinusal 28 Unión sino-tubular 26 Aorta ascendente proximal 30 Aorta ascendente distal 25 Arco aórtico transverso 28 Arco aórtico distal 27 Istmo 26 Aorta descendente 27 Aorta infradiafragmática 27 Aorta a la altura del tronco celíaco 25 Aorta a la altura de la arteria mesentérica superior 23 Aorta a la altura de las arterias renales 28 Aorta infrarrenal 35 Tronco de la arteria pulmonar de 20 mm de diámetro. Corazón de tamaño normal. Ateromatosis cálcica de arteria coronarias Linfonodos mediastínicos de tamaño normal. Superficies pleurales y pericardio sin alteraciones. Árbol traqueo-bronquial principal permeable. Escaso contenido hipodenso en la tráquea, que puede corresponder a secreciones. Pulmones adecuadamente insuflados, sin imágenes de condensación ni nódulos > a 4 mm. Esqueleto torácico sin lesiones. Hernias Bochdalek, sin signos de complicación
Impresión: Aneurisma de la aorta abdominal infrarrenal Ateromatosis aortica y de arterias coronarias.